Tomografía computada de tórax

Hallazgos:
La distancia del esternón a: Tronco venoso braquiocefálico: 12 mm. Aorta ascendente: 26 mm. Pared libre del ventrículo derecho: contacta al esternón. Árbol tráqueo-bronquial principal permeable. Grandes vasos mediastínicos de trayecto y calibre normal. Fina placa cálcica en arco aortico, segmentos ascendente y descendente sin calcificación significativa. Calcificaciones coronarias finas. Pulmones bien insuflados, sin imágenes de condensación. Pequeña área de enfisema en segmento anterior del lóbulo superior derecho. Nódulos pulmonares subpleurales 2 en segmento basal posterior del lóbulo inferior derecho de 3 y 4mm. 2 nódulos de 1mm en segmento basal lateral del lóbulo inferior derecho. Otros dos nódulos calcificados de 1 mm en segmento lateral y medial del lóbulo medio. Nódulo de 2 mm en segmento inferior lingular y otro calcificado de 1mm en segmento superior de la língula Bandas atelectásicas subsegmentarias en ambas bases. No se observa derrame pleural. No se observa linfonodos mediastínicos aumentados de tamaño. Corazón de tamaño normal. Incidentalmente se observa un nódulo tiroideo derecho de 11mm.

Impresión:
Nódulos pulmonares bilaterales mas probablemente benignos. Bandas atelectásicas subsegmentarias en ambas bases. Ateromatosis aórtica y coronaria. Nódulo tiroideo derecho.